Hallazgos: Examen técnicamente adecuado, con buena opacificación de la arteria pulmonar y sus ramas. No se observan defectos de llene en el árbol arterial pulmonar compatibles con trombos. Tronco de la arteria pulmonar de 28 mm de diámetro. Cámaras cardiacas de tamaño conservado, con relación VD/VI < 1. Grandes vasos mediastínicos sin alteraciones. No se observan linfonodos mediastínicos aumentados de tamaño. Superficies pleurales y pericardio sin alteraciones. Árbol traqueo-bronquial principal permeable. Nódulo de 3 mm en el plano cisural (imagen 179) del lóbulo medio y nódulo subpleural de 3 mm en el segmento lateral del lóbulo inferior derecho (imagen (imagen 204). Esqueleto torácico sin lesiones traumáticas ni infiltrativas evidentes. Nódulo tiroideo derecho de 5 mm.
Impresión diagnóstica: Examen sin evidencias de tromboembolismo pulmonar. Pequeños nódulos pulmonares derechos de naturaleza indeterminada.